TC de tórax

Descripción de hallazgos:
Tráquea y bronquios de calibre normal. Ocupación de bronquios para ambos lóbulos inferiores, probablemente por secreciones. Condensación en ambos lóbulos inferiores que compromete los segmentos posteriores y laterales y en parte también los segmentos superiores y basal antero-medial del lóbulo inferior derecho. No se observan imágenes de cavitación ni necrosis. Derrame pleural laminar derecho. Grandes vasos de trayecto y calibre conservado. No se observan defectos de llene del territorio vascular pulmonar que sugieran tromboembolismo pulmonar. Corazón de tamaño normal. Pericardio sin alteraciones. Linfonodos mediastínicos e hiliares normales.

Impresión:
Examen negativo para tromboembolismo pulmonar. Signos de neumonía basal bilateral.